Descripción de hallazgos:
Artefacto de movimiento en bases pulmonares, lo que limita la interpretación de los hallazgos. Árbol tráqueo bronquial principal permeable. Opacidades nodulares mal definidas centrolobulillares y peribroncovasculares en el LID y segmento basal posterior del LII, asociadas a algunas áreas de atenuación en vidrio esmerilado y focos de relleno alveolar, con engrosamiento bronquial adyacente, sugerentes de bronquiolitis, hallazgos que no estaban presentes en el examen anterior. Pequeño nódulo en vidrio esmerilado de 7 mm en el segmento posterior del LSD. Superficies pleurales y pericardio sin alteraciones. Corazón de tamaño normal. Grandes vasos mediastínicos de trayecto conservado. Placas ateromatosas calcificadas de pared aórtica. Tronco de la arteria pulmonar mide 31 mm. No se observan linfonodos mediastínicos aumentados de tamaño. Esqueleto torácico sin lesiones destructivas ni traumáticas. Esófago con contenido líquido en su interior y pequeña hernia hiatal.

Impresión:
Opacidades nodulares, focos de relleno alveolar y engrosamiento bronquial en los lóbulos inferiores, mayor en el LID y pequeño nódulo del LSD, de origen inflamatorio-infeccioso. Se sugiere controlar Dilatación de la tronco de la arteria pulmonar. Ateromatosis aórtica. Pequeña hernia hiatal. Dado los hallazgos, no se evalúa RECIST.